Informe de TC de tórax

Hallazgos:
Árbol traqueo bronquial principal permeable. No se observan imágenes de condensación. Múltiples nódulos pulmonares bilaterales descritos en exámenes previos, la mayoría permanecen estables, pero al menos 3 han aumentado de tamaño, a modo de ejemplo, el nódulo pulmonar del segmento anterior del lóbulo superior derecho actualmente mide 7 mm (antes 5 mm) y el nódulo pulmonar en el segmento anterior del lóbulo superior izquierdo actualmente mide 12 mm, antes 10 mm. El nódulo de mayor tamaño del lóbulo inferior derecho permanece estable en 18 mm. No se observa derrame pleural ni neumotórax. No se observan linfonodos mediastínicos aumentados de tamaño. Persisten linfonodos supraclaviculares izquierdos prominentes, menores de 10 mm, sin cambios. Grandes vasos mediastínicos de calibre normal, la aorta ascendente mide 33 mm y el tronco de la arteria pulmonar 25 mm. Ateromatosis cálcica aórtica y de troncos supraaórticos. Corazón de tamaño normal. Leve derrame pericárdico. Esqueleto óseo torácico sin alteraciones. Reservorio en pared torácica anterior izquierda, con catéter con extremo en vena innominada, la que se encuentra muy disminuida de calibre y sin representación tras la inyección de medio de contraste, con discreto aumento de densidad del tejido adiposo adyacente, ya presente en estudio previo.

Impresión:
Nódulos pulmonares bilaterales, compatibles con implantes secundarios, algunos de ellos han aumentado de tamaño. Leve derrame pericárdico. Signos de trombosis crónica de vena braquiocefálica izquierda.